Hallazgos:
Tráquea y bronquios principales permeables y de calibre normal. En el parénquma pulmonar, no se observan nódulos ni focos de condensación. Escasas imágenes en vidrio esmerilado de distribución peribronquial en el lóbulo superior derecho, que puede estar dado por cambios inflamatorios peribronquiales. Superficies pleurales normales. Grandes vasos de configuración y calibre conservado. Corazón de tamaño normal. No se observan linfonodos hiliares o mediastínicos aumentados de tamaño. Vía venosa con extremo en vena cava superior. Múltiples lesiones focales hepáticas de aspecto metastásico.

Impresión:
Examen sin evidencias de diseminación secundaria intratorácica. Cambios de aspecto inflamatorio peribronquial en el lóbulo superior derecho.